Hallazgos: Tráquea y bronquios fuentes permeables. Grandes vasos mediastínicos de calibre y trayecto conservado. No se observan nódulos. Bandas atelectásicas bi basales. Superficies pleurales sin alteraciones. Corazón normal No se observa linfonodos mediastínicos aumentados de tamaño. Esófago escasamente distendido, con dudoso engrosamiento de su pared tercio distal que puede estar dado sólo por falta de distensión.